Hallazgos:
Árbol traqueo-bronquial principal permeable. Enfisema pulmonar paraseptal leve. Tenue vidrio esmerilado subpleural bilateral, con predominio basal, asociado algunas quistes aéreos en los lóbulos inferiores, algo mayor a derecha. No se observa bronquiectasias por tracción ni panal. Tampoco imágenes de condensación ni nódulos sospechosos. Superficie pleural y pericardio sin alteraciones. Corazón de tamaño conservado. Calcificaciones coronarias. Stent en arteria DA y coronaria derecha. Ateromatosis parcialmente calcificada de la aorta. Engrosamiento parietal circunferencial del esófago distal, unión gastroesofágica y de la región cardial. No se identifica linfonodos mediastínicos aumentados de tamaño. Estructura ósea visible sin lesiones traumáticas ni destructivas evidentes.

Impresión:
Engrosamiento parietal de esófago distal y unión gastroesofágica, de aspecto neoplásico, concordante con el antecedente clínico. Enfisema pulmonar y signos de enfermedad pulmonar difusa con patrón no UIP. Considerar entre los diagnósticos diferenciales neumonía intersticial descamativa (DIP) y neumonía intersticial no específica (NSIP). Ateromatosis aortocoronaria.